TOMOGRAFÍA COMPUTADA DE TÓRAX
ANTECEDENTES CLÍNICOS: Neoplasia pulmonar en estudio. Obs tromboembolismo pulmonar.
HALLAZGOS: En el territorio vascular pulmonar no se observan defectos de llene que sugieran trombos. El tronco de la arteria pulmonar de calibre conservado, mide 26 mm. Corazón con aumento de tamaño del VI. No se observan signos sugerentes de sobrecarga derecha. Aorta torácica de trayecto y calibre conservado. Placas de ateroma en la pared aórtica y en arterias coronarias. Tráquea y bronquios permeables. Enfisema pulmonar de predominio centrolobulillar mayor en las regiones superiores. Persiste la extensa condensación en el lóbulo inferior izquierdo con una masa central que se extiende hasta la región hiliar de aspecto neoplásico. Persiste también el derrame y engrosamiento pleural izquierdo de similar cuantía que en estudio anterior. También se observa compromiso del diafragma y extensión a la región superior del abdomen. Engrosamiento difuso de septos interlobulillares de similar cuantía que en estudio anterior. En el pulmón derecho persiste el patrón en vidrio esmerilado difuso, de leve mayor densidad que en estudio anterior. Derrame pleural derecho marginal. Adenopatías mediastínicas e hiliares bilaterales descritas en estudio anterior. Hernia hiatal. Estructura ósea sin lesiones destructivas o infiltrativas.
IMPRESIÓN DIAGNÓSTICA: Examen sin hallazgos sugerentes de tromboembolismo pulmonar. Masa pulmonar izquierda de aspecto neoplásico con compromiso pleural y diafragmático izquierdo. Enfisema pulmonar. Cardiomegalia Signos de edema pulmonar de similar cuantía que en estudio previo. Persiste el extenso vidrio esmerilado a derecha que pudiese ser de origen inflamatorio o congestivo.